TOMOGRAFÍA COMPUTADA DE TÓRAX

DESCRIPCIÓN DE HALLAZGOS:
Árbol traqueo-bronquial principal permeable. Pulmones adecuadamente insuflados, sin imágenes de condensación. Nódulo de 6 mm en el segmento anterior del LSD (Imagen 137) y nódulo de 3 mm en el segmento basal anteromedial del LII (imagen 202), ambos sin cambios significativos. Superficies pleurales y pericardio sin alteraciones. Corazón de tamaño normal. Grandes vasos mediastínicos de trayecto y calibre conservado. No se identifica linfonodos mediastínicos, hiliares ni axilares aumentados de tamaño. Esqueleto torácico sin lesiones.

IMPRESIÓN:
Pequeños nódulos pulmonares, sin cambios significativos.